Tomografía computada de tórax

Hallazgos:
Árbol traqueo-bronquial principal permeable. Pequeñas imágenes de condensación - atelectasia en segmentos basales laterales y posteriores de ambos lóbulos inferiores, de predominio a derecha. Se asocia la asocia la presencia de escaso vidrio esmerilado en bases pulmonares. Algunas opacidades lineales subpleurales en segmentos posteriores, inespecíficas. No se observan nódulos pulmonares sospechosos. Pericardio sin alteraciones. Derrame pleural laminar bilateral. Aorta de calibre y trayecto normal. Tronco arterial pulmonar mide 28 mm. No se observan adenopatías mediastínicas. Algunos linfonodos axilares bilaterales de morfología redondeada. Cambios de aspecto edematoso del tejido celular subcutáneo de la pared toracoabdominal. Hernia hiatal por deslizamiento.

Impresión diagnóstica:
Imágenes de condensación - atelectasia en ambos lóbulos inferiores, de predominio derecha. Derrame pleural bilateral laminar. Cambios de aspecto edematoso del tejido celular subcutáneo de la pared toracoabdominal. Hernia hiatal